Hallazgos: Tráquea y bronquios principales permeables. En el segmento lateral del LM hay nódulo de 5 mm previamente no visible (imagen 85) y otro de similar tamaño en el LSD (imagen 64). El resto de los nódulos pulmonares descritos en estudio previo permanece estable. Corazón y vasos mediastino de calibre y trayecto normal, no se demostró imagen de tromboembolismo. no hay adenopatías mediastínicas. Reservorio de quimioterapia bien posicionado, en la subcutánea la pared torácica superior izquierda, que extremo distal del catéter en vena cava superior. Ateroma con placas parcialmente calcificadas del arco y segmento descendente de la aorta torácica.
Impresión: Dos nódulos pulmonares nuevos en campo derecho, de 5 mm cada uno. Resto de nódulos pulmonares permanece estable.